TC de tórax

Hallazgos:
Árbol traqueo-bronquial principal permeable. Bronquiectasias cilíndricas bilaterales, sin cambios. No se observa focos de condensación. Nódulo paracisural en el segmento anterior del lóbulo superior derecho (imagen 146) sin variaciones en su tamaño. No se observa nuevos nódulos pulmonares. Pequeños nódulos calcificados benignos. Grandes vasos mediastínicos de calibre conservado. Escasas calcificaciones parietales en aorta descendente. Pericardio sin alteraciones. Calcificación pleural en relación al segmento anterior del lóbulo superior izquierdo, sin cambios. No se observa derrame pleural. Corazón de tamaño normal. Ateromatosis coronaria. No se observa linfonodos mediastínicos aumentado de tamaño. Linfonodos calcificados mediastínicos, cervicales y axilares derechos sin variaciones. Esqueleto torácico sin evidencia de lesiones traumáticas ni destructivas. Cambios degenerativos multisegmentarios. Hernia hiatal, sin signos de complicación.

Impresión:
Pequeño nódulo pulmonar paracisural derecho, estable. Bronquiectasias cilíndricas bilaterales. Ateromatosis aortocoronaria. Hernia hiatal.